Descripción de hallazgos: Examen técnicamente adecuado, con buena opacificación de la arteria pulmonar y sus ramas. No se observa defectos de llene en las ramas de la arteria pulmonar. Tronco de la arteria pulmonar de 24 mm de diámetro. Cámaras cardiacas de tamaño conservado, con relación VD/VI < 1. Pericardio sin alteraciones. Grandes vasos mediastínicos de trayecto y calibre normal, con leve ateromatosis aórtica. Adenopatías hiliares izquierdas de hasta 8 mm y prevascular de 9 mm, sin cambios. Superficies pleurales sin alteraciones. Vía aérea central permeable. No se observan imágenes de condensación. Pequeño imagen cistoídea basal izquierda, nódulo sólido de 7 mm en el segmento anterior de lobulo superior derecho.Otro pequeño nodulo de 7 mm basal posterior izquierdo y pequeño quiste sin cambios. No se observa lesiones óseas destructivas. Hemangioma en el cuerpo vertebral T11, sin cambios.
Impresión diagnóstica: Examen negativo para tromboembolismo pulmonar. Resto de estudio sin cambios significativos.